Tomografía computada de tórax

Descripción de hallazgos:
Árbol traqueo-bronquial principal permeable. Pulmones adecuadamente insuflados, sin imágenes de condensación. Nódulos sólidos de 2 mm en el segmento anterior del lóbulo superior derecho (imagen 142) y de 3mm en el segmento lateral del lóbulo medio (imagen 214). Superficies pleurales y pericardio sin alteraciones. Corazón de tamaño normal. Grandes vasos mediastínicos de trayecto y calibre normales. Linfoadenopatías paracardíacas de 8 mm. No se observan otros linfonodos mediastínicos aumentados de tamaño. Esqueleto torácico sin lesiones infiltrativas. Incipientes cambios degenerativos interdiscales de la columna dorsal.

Impresión:
Linfoadenopatías paracardíacas . Pequeños nódulos sólidos pulmonares de naturaleza indeterminada.